TC de tórax
Hallazgos: Árbol traqueobronquial principal permeable. Leve engrosamiento bronquial difuso. Enfisema paraseptal con bulas apicales de hasta 30 mm. Han aparecido múltiples imágenes en vidrio esmerilado centrolobulillares y peribronquiales de predominio derecho. No se observa focos de condensación ni nódulos sospechosos. Algunos nódulos calcificados de aspecto benigno. No se observa derrame pleural ni pericárdico. Pequeña hernia de Bochdalek izquierda previamente descrita. Corazón de tamaño normal. Grandes vasos mediastínicos de trayecto y calibre normal. Disminución de tamaño del linfonodos retrotraqueal, mide 6 mm (antes 8mm). No se observa lesiones óseas traumáticas ni destructivas. Reservorio de quimioterapia izquierda con catéter con extremo distal en vena cava superior.
Impresión: Control de cáncer testicular sin evidencia de diseminación torácica. Engrosamiento bronquial asociado a vidrio esmerilado centrolobulillar y peribronquial compatible con un compromiso inflamatorio-infeccioso. Enfisema pulmonar.